Tomografía computada de tórax

Descripción de hallazgos:
Árbol traqueo bronquial principal permeable. No se observa nódulos pulmonares. Fina banda parenquimatosa cicatrizal lingular inferior. Estructuras vasculares mediastínicas sin alteraciones. No se observa linfonodos mediastínicos aumentados de tamaño. Grandes vasos mediastínicos sin alteraciones. Cámaras cardíacas de tamaño normal.

Impresión:
Sin signos sugerentes de diseminación intratorácica de su enfermedad de base.